INFORME DE TC DE TÓRAX

HALLAZGOS:
Tráquea y bronquios principales permeables. Divertículo traqueal derecho de 9 mm en el tercio superior. No se observa imágenes de condensación ni nódulos pulmonares sospechosos. Pequeño nódulo calcificado de 2 mm en el LID derecho, benigno. No se observa derrame pleural. Corazón de tamaño normal. Pericardio sin alteraciones. Grandes vasos mediastínicos de trayecto y calibre normales. No se observa linfonodos mediastínicos aumentados de tamaño. No se observa lesiones óseas infiltrativas ni destructivas.

IMPRESIÓN:
Sin hallazgos patológicos.